Informe de TC de tórax

Descripción de hallazgos:
Árbol tráqueo-bronquial principal permeable. Pulmones bien insuflados, sin imágenes de condensación. Opacidades reticulares y en vidrio esmerilado bilateral de predominio en las regiones medias con respeto relativo de los senos costofrénicos asociado a bronquioloectasias por tracción Nódulos y opacidades nodulares bilaterales, al menos 15, de hasta 6 mm de diámetro, de similar tamaño y características. No se observa derrame pleural. La aorta ascendente mide 47 mm y la descendente 31 mm. El tronco de la pulmonar mide 31 mm. Corazón de tamaño normal. No se observa linfonodos mediastínicos aumentados de tamaño. Espondilosis torácica.

Impresión:
Signos de enfermedad pulmonar intersticial sin características típicas de UIP. Numerosos nódulos pulmonares de naturaleza indeterminada. Dilatación de aorta ascendente. Leve dilatación del tronco de la pulmonar. Calcificaciones parietales aórticas. Espondilosis torácica.